TOMOGRAFÍA COMPUTADA DE TÓRAX

DESCRIPCIÓN DE HALLAZGOS:
Vía aérea principal permeable. Tubo traqueal con extremo distal a 32 mm de la carina. Se han resuelto los focos de condensación y vidrio esmerilado bilaterales descritos previamente. Atelectasia parcial del lóbulo inferior izquierdo. Engrosamiento septal liso bilateral difuso. No se observa nódulos de carácter sospechoso. Leve derrame pleural derecho. Grandes vasos mediastínicos permeables y de calibre conservado. Catéter yugular izquierdo con extremo distal en aurícula derecha. Corazón levemente aumentado de tamaño. No se observa derrame pericárdico. No se identifica adenopatías. Sonda enteral avanzada a abdomen. No se observa lesiones óseas destructivas.

IMPRESIÓN:
Resolución del compromiso alveolar bilateral. Signos de edema pulmonar. Leve derrame pleural derecho. Cardiomegalia leve.